Descripción de hallazgos:
Persiste el engrosamiento parietal difuso a nivel del arco aórtico y de los vasos supra aórticos, más acentuado a nivel de las carótidas. La carótida izquierda se observa ocluida desde su origen, mientras la carótida derecha presenta una estenosis significativa en su porción distal a nivel del hioides. Las arterias subclavias se encuentran permeables, sin estenosis visible en sus trayectos. No se observa realce parietal con el uso de medio de contraste en fases tardías. Ateromatosis cálcica de las raíza aórtica, arterias coronarias, arco aórtico y aorta abdominal, que no determinan estenosis significativas. Algunas placas de ateroma calcificado a nivel de ambas carótidas, las arterias bronquiales no presentan variaciones. Arteria pulmonar de 25 mm de diámetro a nivel del tronco. Vía aérea principal permeable. No se observa focos de condensación, ni nódulos sospechosos. Superficies pleurales y pericardio sin alteraciones. No se observa adenopatías mediastínicas. No se observa lesiones óseas traumáticas ni infiltrativas.

Impresión:
Control de enfermedad de Takayasu, con compromiso del arco aórtico y vasos supraaórticos, determinando estenosis significativa a nivel de la arteria carótida común derecha y oclusión de la arteria carótida común izquierda, sin variaciones significativas respecto a estudio previo. Ateromatosis aórtica y de arterias coronarias.